Tomografía computada de tórax

Hallazgos:
Adecuado contraste de arteria pulmonar y ramas principales, sin defectos de llene sugerentes de trombos. El tronco de la arteria pulmonar mide 40 mm (previamente medía 43 mm.). Vena cava superior izquierda persistente drenando al seno coronario. Catéter yugular izquierdo con su extremo distal en su lumen. Se ha clampleado pequeña vena braquio cefálica izquierda que comunicaba la vena cava izquierda persistente con el cayado de la vena ácigos.. Drenaje venoso pulmonar anómalo de los segmentos posteriores del lóbulo superior derecho hacia la cara posterior de la vena cava superior. Drenaje venoso pulmonar del lóbulo medio y lóbulo inferior derecho permeables, con lumen de 3 mm hacia la aurícula izquierda. Corazón aumentado de tamaño, con crecimiento de las cavidades derechas. Tráquea y bronquios principales permeables. Persisten los signos de edema intersticial y pequeños focos de condensación en el lóbulo superior derecho. Fenómenos atelectásicos en ambos lóbulos inferiores Derrame pleural derecho de leve cuantía. Alambres de esternotomía continuos. Electrodos epicárdicos.